Tomografía computada de tórax

Antecedentes:
CA testicular de control.

Descripción de hallazgos:
Tráquea y bronquios principales permeables. Estructuras vasculares mediastínicas de trayecto y calibre normal. Catéter de quimioterapia con su extremo distal en vena cava superior. No se observa linfonodos mediastínicos aumentados de tamaño. Corazón de tamaño normal. Pericardio fino. Pequeño nódulo pulmonar en lóbulo medio y lóbulo inferior izquierdo, sin cambios (imagen 137 y 283 respectivamente). Banda densa residual en segmento lingular inferior. Superficie pleural lisa.

Impresión diagnóstica:
Pequeños nódulos pulmonares estables en tamaño.